Hallazgos: Examen técnicamente adecuado, con buena opacificación de la arteria pulmonar y sus ramas. No se observan defectos de llene en el árbol arterial pulmonar compatibles con trombos. Tronco de la arteria pulmonar de 24 mm de diámetro. Cámaras cardiacas de tamaño conservado, con relación VD/VI < 1. Grandes vasos mediastínicos de calibre normal, permeables. Placas de ateroma calcificadas en aorta torácica, ramas supraaórticas y arterias coronarias. Linfonodo calcificado paratraqueal inferior derecho de 12 mm.No se observan otros linfonodos mediastínicos aumentados de tamaño. No se observa derrame pleural. Pericardio sin alteraciones. Árbol traqueo-bronquial principal permeable. Engrosamiento bronquial difuso. Múltiples nódulos calcificados en el lóbulo superior derecho, asociado a atelectasia subsegmentarias y bandas parenquimatosas, de aspecto cicatricial y que no han variado significativamente con respecto al estudio previo. También se identifica un pequeño nódulo subpleural calcificado en el segmento superior del lóbulo inferior derecho, no presente en estudio previo. Algunas opacidades nodulares centrolobulillares mal definidas bilaterales de predominio en lóbulo medio y en lóbulos superiores, que pueden estar en relación con el hábito tabáquico. Leve enfisema paraseptal de predominio en ápices pulmonares. Esqueleto torácico sin lesiones infiltrativas evidentes. Fracturas costales bilaterales antiguas. Nódulos tiroideos hipodensos izquierdos, sin cambios significativos.
Impresión diagnóstica: Examen sin evidencia de tromboembolismo pulmonar. Opacidades retractiles pulmonares y nódulos calcificados en el lóbulo superior derecho, de aspecto cicatricial. Leve enfisema pulmonar y signos de bronquiolitis de la vía aérea pequeña. Ateroesclerosis aortocoronaria y de vasos supraaórticos.